TC de tórax
Descripción de hallazgos: La glándula tiroides se observa significativamente aumentada de tamaño, mide hasta 58mm de diámetro anteroposterior, presenta bordes nodulares y calcificaciones internas. Se extiende hacia distal levemente bajo la orquilla esternal; rodea, desplaza y comprime la tráquea bajo el cartílago cricoides en la región subglótica. La estrechez de la traquea es mayor del 70%. Árbol traqueo-bronquial principal permeable. Pulmones adecuadamente insuflados, sin imágenes de condensación ni nódulos. Pequeña zona focal de vidrio esmerilado en segmento superior del LID, inespecífico. Superficies pleurales y pericardio sin alteraciones. Corazón de tamaño normal. Grandes vasos mediastínicos de calibre normal, desplazados a nivel cervical por la tiroides. No se observan linfonodos mediastínicos aumentados de tamaño. Linfonodos axilares aumentados de tamaño, el mayor a derecha de 16 mm de diámetro menor, de aspecto inflamatorio. Esqueleto torácico sin lesiones.
Impresión diagnóstica: Gran bocio nodular con extensión intratorácica y estenosis significativa de la traquea.